Informe de TC de tórax
Descripción de hallazgos: Árbol traqueo bronquial principal permeable. No se observan imágenes de condensación. Nódulo de forma poligonal del segmento lateral del lóbulo medio de 5 mm, sin cambios. El nódulo subsólido del LSD visible previamente no está presente en este control. Superficie pleural y pericardio sin alteraciones. Corazón de tamaño normal. Placas ateromatosas calcificadas aórticas de vasos supra aórticos y arterias coronarias. Superficies pleurales y pericardio sin alteraciones. Placa de ateroma calcificada de pared aórtica. No se observa linfonodos aumentados de tamaño. Esqueleto torácico sin lesiones destructivas. Signos de tiroidectomía derecha.
Impresión: Nódulo pulmonar del lóbulo medio sin cambios. Regresión del nódulo subsólido del LSD